Informe de TC de tórax

Hallazgos:
Examen técnicamente adecuado, con buena opacificación de la arteria pulmonar y sus ramas. No se observan defectos de llene en el árbol arterial pulmonar compatibles con trombos. Tronco de la arteria pulmonar de 29 mm de diámetro. Cámaras cardíacas de tamaño conservado, con relación VD/VI < 1. Aorta ascendente mide 31 mm y la descendente 28 mm respectivamente. Algunas placas ateromatosas calcificadas parietales. No se observan linfonodos mediastínicos aumentados de tamaño. Corazón de tamaño normal. Pericardio sin alteraciones. Enfisema paraseptal y centrolobulillar mayor en lóbulos superiores asociado a leve engrosamiento de las paredes bronquiales. No se observan nódulos pulmonares. Esqueleto torácico sin alteraciones.

Impresión diagnóstica:
Examen negativo para tromboembolismo pulmonar. Enfisema pulmonar. Engrosamiento de las paredes bronquiales. Ateromatosis aórtica.